TOMOGRAFÍA COMPUTADA DE TÓRAX

HALLAZGOS:
Árbol tráqueo-bronquial principal permeable, identificando un divertículo traqueal. Grandes vasos mediastínicos de trayecto normal. La aorta ascendente presenta un diámetro máximo de 5.1 cm, sin cambios respecto a examen previo Pulmones bien insuflados, sin imágenes de condensación. En segmento basal posterior de LII, se observan un nódulo de 3 mm y en el segmento basal lateral un nódulo también de 3 mm que no presentan variación al comparar con examen previo. No se observa derrame pleural. No se observa linfonodos mediastínicos aumentados de tamaño. Corazón de tamaño normal. Reservorio de quimioterapia con extremo distal de catéter en aurícula derecha. Elementos de sutura en tercio distal de esófago.

IMPRESIÓN:
Pequeños nódulos de aspecto indeterminado sin cambios al comparar con estudio previo. Aneurisma de aorta ascendente, sin cambios respecto a examen previo.